TC de tórax

Descripción de hallazgos:
La aorta torácica no presenta engrosamientos parietales que sugieran cambios inflamatorios. Placa de ateroma en el origen del tronco arterial braquiocefálico. Inmediatamente distal a su origen se observa un engrosamiento parietal de límites parcialmente definidos que aumenta su densidad en forma significativa luego del uso del contraste endovenoso. Esta alteración no produce disminución del calibre vascular e impresiona corresponder a cambios inflamatorios parietales. Similar engrosamiento parietal se observa en la arteria subclavia izquierda previo a la emergencia de la arteria vertebral, la que tampoco muestra disminución del calibre vascular. Las arterias carótidas son de calibre normal en todo su trayecto, no muestran áreas de estenosis ni engrosamientos parietales así como tampoco las arterias vertebrales. El territorio vascular pulmonar no presenta alteraciones. Corazón de tamaño conservado. Arterias coronarias permeables y sin evidentes alteraciones proximales. Se realizaron cortes complementarios abdominales observándose un engrosamiento parietal concéntrico de la aorta, leve en la región inmediatamente inferior del diafragma y más destacado en la porción infrarrenal y en relación a la arteria ilíaca común derecha, con densidad que también aumenta significativamente luego del uso de contraste endovenoso especialmente en la periferia. La arteria ilíaca común derecha y la aorta abdominal infrarrenal está levemente disminuida de calibre. En el parénquima pulmonar no se observan focos de condensación ni signos de enfermedad intersticial.

Impresión:
Hallazgos tomográficos compatibles con arteritis que compromete la pared del tronco arterial braquiocefálico en su porción proximal y de un corto trayecto de la arteria subclavia izquierda, sin disminución del calibre vascular. Cambios inflamatorios en aorta abdominal y arteria ilíaca común derecha.